Informe de TC de tórax
Hallazgos: Examen técnicamente adecuado, con buena opacificación de la arteria pulmonar y sus ramas. No se observan defectos de llene en el árbol arterial pulmonar compatibles con trombos. Tronco de la arteria pulmonar de 22 mm de diámetro. Cámaras cardiacas de tamaño conservado, con relación VD/VI < 1. No se identifica derrame pericárdico. Grandes vasos mediastínicos sin alteraciones. Árbol traqueo-bronquial principal permeable. Pulmones adecuadamente insuflados, sin imágenes de condensación. Opacidades apicales de bilaterales, de aspecto cicatricial. Atelectasias subsegmentarias bibasales, asociado a algunas opacidades reticulares en la porción declive de ambos lóbulos inferiores y algunas bronquectasias en el segmento basal posterior del lóbulo inferior derecho. No se identifica derrame pleural. No se observan linfonodos mediastínicos aumentados de tamaño. Esqueleto torácico sin lesiones traumáticas ni infiltrativas evidentes.
Impresión: Examen sin evidencias de tromboembolismo pulmonar. Atelectasias subsegmentarias bibasales. Engrosamiento apical bilateral de aspecto cicatricial